Informe de TC de tórax

Hallazgos:
Vía aérea principal permeable. No se observa focos de condensación ni nódulos pulmonares sospechosos. No se observa derrame pleural. Grandes vasos mediastínicos de calibre normal. Calcificaciones parietales en el arco aórtico y aorta descendente y mínimas calcificación en la aorta ascendente tubular. Corazón de tamaño conservado. Calcificaciones en arterias coronarias. No se observa adenopatías mediastínicas ni axilares. Esqueleto torácico sin lesiones destructivas.

Impresión:
Ateromatosis aortocoronaria.